TC de tórax

Hallazgos:
Árbol traqueo-bronquial principal permeable. Bronquiectasias cilíndricas bilaterales algo más acentuada hacia ambos ápices. Engrosamiento bronquial parietal bilateral y algunas imágenes de tapones mucosos basales posteriores a derecha . Focos de relleno alveolar bilaterales de predominio periférico asociado a imágenes de vidrio esmerilado en el segmento anterior del lóbulo superior izquierdo, superior del lóbulo inferior izquierdo y basal posterior del lóbulo inferior derecho este último de mayor tamaño que las anteriores, asociado a imágenes de broncograma aéreo. Derrame pleural derecho de leve cuantía. Corazón de tamaño normal. Grandes vasos mediastínicos de trayecto y calibre normales. linfonodos mediastínicos aumentados de tamaño, sin caracteres de adenopatía. Fractura noveno y décimo arco costal lateral derecho. No se visualizan lesiones de aspecto infiltrativo.

Impresión:
Focos de condensación bilaterales de distribución periférica con dominante en el segmento basal posterior del lóbulo inferior derecho, de aspecto inflamatorio - Infeccioso. Derrame pleural derecho de leve cuantía.